Tomografía computada de tórax

Descripción de hallazgos:
Árbol traqueo-bronquial principal permeable. Innumerables nódulos pulmonares sólidos, bilaterales, de igual tamaño y ubicación con respecto a estudio previo. A modo de ejemplo, el nódulo de mayor tamaño ubicado en el segmento basal posterior del lóbulo inferior izquierdo mide 9 mm (imagen 237), sin cambios respecto a estudio previo. No se observa nuevos nódulos ni condensaciones. Linfonodos mediastínicos de tamaño y aspecto normal. Superficies pleurales y pericardio sin alteraciones. Corazón de tamaño normal. Ateromatosis calcificada de la aorta y de arteria coronaria izquierda. Grandes vasos mediastínicos de calibre y trayecto normales. Esqueleto torácico sin lesiones infiltrativas evidentes. Hernia hiatal por deslizamiento sin cambios.

Impresión:
Nódulos pulmonares sin cambios significativos respecto a estudio previo. Ateromatosis aórtica y coronaria conocida. Hernia hiatal sin cambios.